Tomografía computada de tórax

Antecedentes clínicos:
By-pass gástrico. Hernioplastía hiatal.

Hallazgos:
Tráquea y bronquios permeables. Atelectasia pasiva en el lóbulo inferior derecho. Ascenso diafragmático. Leve hidroneumotórax izquierdo, sin signos de tabicación. Atelectasia y condensación en el lóbulo inferior izquierdo y língula. Aorta torácica y arteria pulmonar de calibre conservado. Corazón de tamaño normal. No se observan adenopatías hiliares o mediastínicas. Gran hernia hiatal por deslizamiento, lateralizado izquierda con asas intestinales dilatadas en su interior. Se ha administrado medio de contraste oral que se distribuye parcialmente en asas intestinales de la hernia descrita. La pared esofágica e intestinal en el lugar de la anastomosis está parcialmente definida. Líquido perianastomótico y leve cantidad de gas. Estructura ósea sin lesiones destructivas o infiltrativas.

Impresión:
Hidroneumotórax izquierdo. Atelectasia en lóbulo inferior izquierdo y parte de la língula. Hernia hiatal con asas intestinales dilatadas en su interior.